Informe de TC de tórax

Hallazgos:
Árbol traqueo-bronquial principal permeable. Han aparecido focos de relleno alveolar de predominio peribroncovascular hacia lóbulos superiores y segmentos superior y basal posterior del lóbulo inferior derecho. Patrón micronodular de distribución perilinfática bilateral de predominio en lóbulos superiores, algunos confluentes formando nódulos de mayor tamaño de hasta 17 mm y engrosamiento septal interlobulillar hacia los lóbulos superiores, descritos en examen previo. Engrosamiento pleural y derrame pleural bilateral, de mayor cuantía que en examen previo. Corazón de tamaño normal. Pericardio sin alteraciones. Ateromatosis de arterias coronarias. Grandes vasos mediastínicos de trayecto y calibre normales. Ateromatosis aortica y troncos supraaórticos. Leve aumento de tamaño de las adenopatías mediastínicas prevasculares, subcarinales y paratraqueales inferiores que miden hasta 15 mm (antes 14 mm). Esqueleto torácico sin lesiones traumáticas ni infiltrativas evidentes. Resto del examen sin variación.

Impresión:
Nuevos focos de relleno alveolar bilaterales de probable origen inflamatorio- infeccioso. Resto del compromiso del parénquima pulmonar sin variación significativa. Derrame pleural bilateral, de mayor cuantía. Leve aumento de tamaño de las adenopatías mediastínicas. Resto sin cambios significativos.